Tomografía computada de tórax

Antecedentes clínicos:
Obs tromboembolismo pulmonar. Insuficiencia respiratoria aguda.

Descripción de hallazgos:
En el territorio vascular pulmonar no se observan defectos de llene que sugieran trombos. El tronco de la arteria pulmonar es de calibre normal, mide 25 mm. Corazón de tamaño normal. La relación VD - VI es menor de 1. Aorta torácica de trayecto y calibre conservado con placas de ateroma parietales. Linfonodos hiliares y mediastínicos de tamaño normal. Tráquea y bronquios permeables. Engrosamiento bronquial bilateral y secreciones traqueobronquiales bilaterales. Atelectasias basales posteriores bilaterales, mayor izquierda y condensación subpleural en la base izquierda.. En el lóbulo inferior izquierdo las secreciones ocupan el bronquio principal para este lóbulo y en lado derecho parcialmente el bronquio para este lóbulo. No se observan nódulos sospechosos No se observa derrame pleural. Estructura ósea sin lesiones destructivas o infiltrativas.

Impresión diagnóstica:
Examen sin hallazgos sugerentes tromboembolismo pulmonar. Atelectasias en ambos lóbulos inferiores, mayor izquierda asociado a ocupación bronquial por secreciones. Condensación subpleural basal posterior izquierda.